INFORME DE TC DE TÓRAX
HALLAZGOS: Vía aérea principal permeable. Escasos fenómenos de impactación mucosa en vía aérea distal. No se observa focos de condensación ni nódulos pulmonares sospechosos. Superficies pleurales sin alteraciones. No se observa derrame. Grandes vasos mediastínicos de trayecto y calibre conservados. Corazón de tamaño normal. Calcificaciones en arterias coronarias y aorta descendente. Linfonodos mediastínicos de tamaño normal. Esqueleto torácico sin lesiones destructivas.
IMPRESIÓN: Ateromatosis aorto-coronaria.